TOMOGRAFÍA COMPUTADA DE TÓRAX

DESCRIPCIÓN DE HALLAZGOS:
Tráquea y vía aérea principal permeables, de calibre normal. Pulmones adecuadamente insuflados. No se observan focos de condensación, signos de derrame pleural ni neumotórax. Pequeño nódulo pulmonar calcificado de 2 mm en el segmento apical del lobulo superior derecho, de aspecto benigno. Corazón de tamaño normal. No hay derrame pericárdico. No se observan adenopatías mediastínicas. Aorta, vena cava inferior y grandes vasos de trayecto y calibre conservado.

IMPRESIÓN:
Examen sin hallazgos de significado patológico.